HALLAZGOS: Árbol traqueo-bronquial principal permeable. Pulmones sin imágenes de condensación, con algunos nódulos sólidos bilaterales de distribución al azar, el mayor de ellos mide 15 mm y se ubica en el segmento basal anteromedial izquierdo, en contacto con la superficie pleural. Existe además un nódulo en vidrio esmerilado con burbujas de gas y signo del “halo reverso” en la periferia del segmento superior del LII, de 13 mm, inespecífico. Tenues opacidades en vidrio esmerilado peribroncovasculares en el lóbulo superior derecho. Superficies pleurales sin alteraciones. Leve cantidad de líquido pericárdico. Corazón de tamaño normal. No hay representación de la vena yugular izquierda ni constraste de las venas subclavia e innominada izquierdas. El tronco de la arteria pulmonar mide 26mm de diámetro. Catéter venoso subclavio izquierdo, con extremo en vena cava superior. Adenopatías mediastínicas subaórticas, retrocrurales y supraclaviculares izquierdas, en estas dos últimas ubicaciones dispuestas en conglomerados, que alcanzan aproximadamente 47mm en su eje mayor a nivel supraclavicular. Esqueleto torácico sin lesiones de aspecto agresivo.
IMPRESIÓN DIAGNÓSTICA: Nódulos pulmonares bilaterales y adenopatías mediastínicas y supraclaviculares izquierdas compatibles con compromiso secundario de su primario conocido. Tenues opacidades en vidrio esmerilado en LSD, pudieran ser de origen inflamatorio. Signos de trombosis de venas subclavia, innominada y yugular izquierdas. Leve derrame pericárdico.